INFORME DE TC DE TÓRAX

DESCRIPCIÓN DE HALLAZGOS:
Artefacto de movimiento mayor en las bases pulmonares que degrada la calidad de la imagen. Árbol traqueo bronquial principal permeable y sin signos de interrupción de su pared. Tubo endotraqueal con extremo distal a 4 cm de la carina. Se mantienen las extensas opacidades difusas de predominio en vidrio esmerilado y algunas áreas de consolidación, distribución asimétrica de predominio en lóbulos inferiores y pulmón derecho, asociado a broquiolectasias por tracción, quistes y panalización hacia el segmento posterior del LSD. Leve neumotórax izquierdo. Importante pneumomediastino que diseca hasta el origen de los hilios pulmonares y extenso enfisema de partes blandas mayor en el tercio superior del tórax y cervical. Cardiomegalia. Pericardio sin alteraciones. Grandes vasos mediastínicos de trayecto y calibre normales, sin mayores cambios respecto a examen previo. Placas ateromatosas en aorta, vasos carotideos y arterias coronarias. Adenopatías mediastínicas aumentadas de tamaño, de hasta 13 mm en ubicación hiliar derecha, con finas calcificaciones. Sonda nasogástrica en esófago torácico con extremo distal en estómago. Aerobilia de similar cuantía que en examen previo.

IMPRESIÓN DIAGNÓSTICA:
Extenso enfisema de partes blandas de tórax y pneumomediastino. Leve neumotórax izquierdo. Signos de enfermedad pulmonar intersticial fibrosa sin cambios. Ateromatosis aórtica, carotídea y en arterias coronarias. Aerobilia.